Hallazgos: Árbol traqueo-bronquial principal permeable. Similar extensión de las opacidades en vidrio esmerilado descritas previamente, persisten bandas parenquimatosas periféricas en el pulmón derecho. Persiste opacidad focal nodular del segmento posterior del lóbulo superior derecho, de similar tamaño y característica respecto a tomografía reciente, pero significativamente menor que en tomografía de ingreso del 3 de agosto. Persisten los pequeños nódulos pulmonares bilaterales sólidos, de similar número y tamaño. Leve enfisema paraseptal. Resolución significativa del derrame pleural izquierdo, actualmente leve y consecuente reexpansión del lóbulo inferior izquierdo y língula. Mínimo neumotórax izquierdo. No se observa engrosamiento pleural izquierdo nodular, sólo discreto engrosamiento liso homogéneo en la zona del derrame. Drenaje multipropósito izquierdo con extremo en el receso lateral del espacio pleural. Cardiomegalia de predominio biauricular. Prótesis valvular mitral. No se observa derrame pericárdico. Grandes vasos mediastínicos de trayecto y calibre normales. Calcificaciones parietales aórticas. Adenopatías hiliares izquierdas y mediastínica paratraqueal inferior izquierda de hasta 11 mm. Esqueleto torácico sin lesiones de aspecto agresivo. Suturas metálicas de esternotomía continuas. Significativa disminución del enfisema de partes blandas de la pared torácica. Colelitiasis. Aerobilia.
Impresión diagnóstica: Resolución significativa del derrame pleural y atelectasias izquierdos. Mínimo neumotórax izquierdo, impresiona secundario a drenaje. Opacidades en vidrio esmerilado, sin cambios significativos Opacidad pulmonar focal del LSD, que ha disminuido significativamente respecto a examen de ingreso. Pequeñas adenopatías hiliares y mediastínicas. Dilatación biauricular. Enfisema pulmonar. Ateromatosis aórtica.